TC de tórax
Hallazgos: Traquea y bronquios permeables, de calibre normal. leve engrosamiento bronquial bilateral. No se observan focos de condensación o nódulos sospechosos. Granulomas calcificados en el pulmón izquierdo. Áreas de menor atenuación en el parénquima pulmonar que sugieren cambios obstructivos de la vía aérea. No se observa derrame pleural. Grandes vasos del mediastino de trayecto y calibre conservado. Placas de ateroma en la pared aórtica. Corazón de tamaño normal. Linfonodos hiliares normales. Linfonodo paratraqueal y subaórtico en el límite de la normalidad (10 mm). No se observan adenopatías supraclaviculares o axilares.
Impresión: Examen sin evidencias de compromiso secundario en el tórax. Signos inflamatorios bronquiales y sugerentes de obstrucción de la vía aérea distal. Ateroesclerosis aórtica.